TC de tórax

Hallazgos:
Árbol traqueo-bronquial principal permeable. Parénquima pulmonar sin imágenes de condensación ni nódulos mayores de 5 mm. Opacidades en banda periféricas posteriores bilaterales, en probable contexto de hipoinsuflación. Corazón de tamaño normal. No se observa derrame pericardico. Grandes vasos mediastínicos de trayecto y calibre normal. Linfonodos mediastínicos de tamaño normal. No se observa derrame pleural. Esqueleto torácico sin lesiones traumáticas.

Impresión:
Examen sin hallazgos patológicos.